Hallazgos:
Se logra adecuado contraste a nivel de arteria pulmonar y ramas segmentarias. No se observan defectos de llene sugerentes de trombos. Arteria pulmonar a nivel de la bifurcación de calibre normal, mide 21 mm. Cámaras cardiacas de tamaño normal, sin desviación de septo y con relación VD/VI menor a 1. Restantes vasos mediastínicos de trayecto y calibre normales. Árbol tráqueo-bronquial principal permeable. Pulmones sin imágenes de condensación ni nódulos sospechosos. No se observa derrame pleural. No se observa linfonodos mediastínicos aumentados de tamaño. Pequeño linfonodo de 6 mm hiliar izquierdo. Lesión osteolítica de bordes escleróticos de aspecto no agresivo en platillo vertebral inferior de T10 con aspecto de nódulo de Schmorl, asociado a fenómeno de vacío del disco intervertebral T10-T11.

Impresión diagnóstica:
Examen sin evidencias de tromboembolismo pulmonar.